Informe de TC de tórax

Hallazgos:
Árbol traqueo-bronquial principal permeable. Pulmones sin imágenes de condensación. Focos de atenuación en vidrio esmerilado periféricos en el lóbulo superior izquierdo y más tenues en los lóbulos inferiores. Micronódulos centrolobulillares periféricos en los lóbulos superiores, pudieran corresponder a bronquiolitis en relación con hábito tabáquico. Nodulillos calcificados en el segmento apicoposterior de lóbulo superior izquierdo, benignos. Trazas de enfisema centrolobulillar. Bronquiolectasias por tracción en la periferia del lóbulo medio. No se observa derrame pleural. Corazón de tamaño normal. Pericardio sin alteraciones Aorta permeable, la raíz impresiona dilatada. No se observan linfonodos mediastínicos aumentados de tamaño. Esqueleto torácico sin evidencia de lesiones traumáticas ni destructivas. Dilatación esofágica secundaria a extensa masa sólida lobulada obstructiva que compromete la unión gastroesofágica y la curvatura menor del estómago. Algunas lesiones hepáticas hipodensas de hasta 13 mm, múltiples nódulos sólidos mesentéricos y omentales, una masa suprarrenal izquierda y líquido peritoneal perihepático y periesplénico. Calcificación puntiforme en el seno renal izquierdo, no obstructiva.

Impresión diagnóstica:
Vidrio esmerilado pulmonar bilateral, inespecífico, pudiera ser de origen inflamatorio. Área de fibrosis focal en el lóbulo medio. Engrosamiento parietal gástrico de aspecto neoplásico, asociado a lesiones focales hepáticas, masa suprarrenal izquierda y signos de carcinomatosis peritoneal.